TC de tórax
Hallazgos: Árbol traqueobronquial principal permeable. Múltiples nódulos sólidos pulmonares bilaterales distribuidos de forma aleatoria de hasta 14 mm (lóbulo superior izquierdo, imagen 130). Engrosamiento septal nodular interlobulillar y peribroncovascular en la base pulmonar derecha, contorno liso, fino. Derrame pleural laminar derecho. Grandes vasos mediastínicos de trayecto y calibre habituales. Ateromatosis calcificada de vasos supraaórticos y aorta. Múltiples conglomerados adenopáticos mediastínicos subcarinales, paraesofágicos e hiliares bilaterales, que miden hasta 29 mm (subcarinal) Las adenopatías hiliares determinan compresión extrínseca del bronquio lobar superior derecho, bronquio intermedio y bronquio del lóbulo medio e inferior derechos, con reducción de calibre de sus lúmenes, y las adenopatías paraesofágicas determinan compresión extrínseca esofágica en su tercio medio. No se observa un plano de clivaje de la adenopatía neoplásica en la pared del esófago. Tiroides aumentada de tamaño a expensas del lóbulo derecho, con nódulo de 26 mm. En mediastino superior se observa un nódulo de 30 mm, lobulado, de estructura levemente heterogénea y de contorno bien delimitado, que capta contraste de similar forma que la glándula tiroides. Corazón de tamaño normal sin derrame pericárdico. Invasión de la vena pulmonar inferior derecha por el conglomerado adenopático descrito. Tejido mamario glandular izquierdo heterogéneo, de parcial caracterización. Implante mamario derecho. Hernia hiatal por deslizamiento. Sin lesiones óseas de aspecto agresivo.
Impresión: Múltiples nódulos sólidos pulmonares bilaterales, compatibles metástasis. Conglomerados adenopáticos mediastínicos e hiliares bilaterales que determina compresión extrínseca con estenosis de bronquios segmentarios derecho y del tercio medio esofágico. Engrosamiento de septos interlobulillares en el lóbulo inferior derecho, posiblemente por edema. Mínimo derrame pleural derecho. Nódulo tiroideo derecho. Nódulo mediastínico superior que impresiona de origen tiroideo. Hernia hiatal por deslizamiento.